Tomografía computada de tórax
Hallazgos: Árbol traqueo-bronquial principal permeable. Impactaciones mucosas en la vía aérea distal en los lóbulos inferiores. No se observa imágenes de condensación. Opacidad nodular focal de bordes irregulares y con presencia de broncograma aéreo que mide 27 mm, ubicada en el segmento posterior del lóbulo superior derecho (Imagen 135). Se observa dos nódulo pulmonares ovalados, de 3 mm ubicados en el segmento apical del lóbulo superior derecho. (Imagen 49 y107). Otros nódulos pulmonares de 2 mm ubicado en el segmento apical del LSD. (Imagen 63) y de 5 mm ubicado en el segmento lateral de LM. (Imagen 137) Opacidades nodulares pequeñas en vidrio esmerilado de hasta 8 mm de predominio en los lóbulos superiores. Enfisema centrolobulillar moderado. Superficies pleurales y pericardio sin alteraciones. Corazón de tamaño normal. Grandes vasos mediastínicos de calibre y trayecto normales. No se observa linfonodos mediastínicos aumentados de tamaño. Linfonodos hiliares derechos levemente aumentados de tamaño hasta 7 mm. Esqueleto torácico sin lesiones óseas traumáticas ni infiltrativas evidentes.
Impresión diagnóstica: Opacidad pulmonar focal del lóbulo superior derecho que puede ser de origen inflamatorio infeccioso vs neoplásico. Se sugiere controlar en 6-8 semanas. Algunos pequeños nódulos pulmonares bilaterales, de carácter indeterminado. Enfisema pulmonar moderado.